TC DE TÓRAX

HALLAZGOS:
Tráquea y bronquios principales permeables. Aorta y grandes vasos mediastínicos de trayecto y calibre normales. Ateromatosis del arco aórtico. No se observa focos de condensación pulmonar. Nódulos pulmonares sólidos bilaterales, sin cambios significativos con respecto a estudio previo, el de mayor tamaño se ubica en língula y mide 6 mm (Imagen 168). No han aparecido otros nódulos. Mínimo enfisema centrolobulillar. Tenues opacidades reticulares subpleurales bibasales, mayor a derecha, que persisten en prono, sin panalización, con aisladas bronquiolectasias por tracción. Superficie pleural y pericárdica sin alteraciones. Corazón de tamaño normal. No se observa linfonodos mediastínicos ni hiliares aumentados de tamaño. Linfonodos hiliares izquierdos. calcificados. No se identifica lesiones óseas destructivas. Calcificaciones mamarias izquierdas.

IMPRESIÓN:
Nódulos pulmonares bilaterales sin cambios. Signos de enfermedad pulmonar intersticial difusa leve. Ateromatosis aórtica.